TOMOGRAFÍA COMPUTADA DE TÓRAX

HALLAZGOS:
Árbol traqueo-bronquial principal permeable. Impactaciones mucosas en la vía aérea periférica en los lóbulos inferiores. Pulmones sin imágenes de condensación ni nódulos. Opacidades reticulares subpleurales en lóbulo superior izquierdo, sugerentes de cambios post-actínicos. Superficies pleurales y pericardio sin alteraciones. Corazón de tamaño normal. Grandes vasos mediastínicos de trayecto y calibre normales. No se observa linfonodos mediastínicos aumentados de tamaño. No se observa lesiones óseas infiltrativas. Secuela de fractura en el primer arco costal izquierdo. Nódulo tiroideo derecho de 13 mm de diámetro. Clips quirúrgicos en región mamaria izquierda. Lesión hepática de aspecto quístico en el segmento IV A, mide 27 mm.

IMPRESIÓN:
Examen sin evidencias de diseminación intratorácica de primario conocido. Nódulo tiroideo derecho.